Tomografía computada de tórax

Hallazgos:
Tráquea y bronquios principales permeables. Moderado engrosamiento de pared bronquial a nivel segmentario y subsegmentario. No se observa dilatación bronquial. No se visualizan focos de condensación. Pequeño nódulo de 2-3 mm en el segmento anterior del lóbulo superior derecho. Superficies pleurales normales. Grandes vasos de configuración y calibre conservados. Lipomatosis mediastínica. Corazón de tamaño normal. No se observan linfonodos hiliares ni mediastínicos aumentados de tamaño. Glándulas suprarrenales sin alteraciones.

Impresión diagnóstica:
Moderados cambios inflamatorios bronquiales. Pequeño nódulo pulmonar derecho más probablemente benigno.